Tomografía computada de tórax

Hallazgos:
Vía aérea central permeable. Nódulo en vidrio esmerilado puro de 6 mm en lóbulo superior derecho (imagen 110). El nódulo descrito no ha variado y no se demostró nuevos nódulos. Persiste la imagen de hernia diafragmática anteromedial paracardíaca derecha de contenido adiposo no complicada, de aproximadamente 6 cm de diámetro, sin cambios. No hay adenopatías o masas mediastínicas. Las superficies pleurales y el pericardio no muestra alteraciones.

Impresión diagnóstica:
Nódulo pulmonar sub sólido, que permanece estable. Hernia diafragmática anteromedial, de similar tamaño y características, sin evidencia de complicación.